TC DE TÓRAX

HALLAZGOS:
Tráquea permeable, con leve disminución del diámetro anteroposterior en relación al aumento de volumen de la glándula tiroides. Bronquios principales permeables. Bronquiectasias cilíndricas en lóbulos inferiores, medio y língula. No se observan imágenes de condensación. Pequeñas opacidades nodulares centrolobulillares en vidrio esmerilado de predominio periférico, en segmentos superiores y basales posteriores de ambos lóbulos inferiores, con menor compromiso de los lóbulos superiores. Atelectasias lineales bibasales. Pericardio sin alteraciones. No se observa derrame pleural. Grandes vasos mediastínicos de trayecto y calibre conservados. Escasas calcificaciones parietales en aorta y tronco braquiocefálico izquierdo. Corazón de tamaño normal. No se observan adenopatías mediastínicas. Esqueleto torácico sin lesiones de aspecto destructiva ni infiltrativo evidentes. Cambios degenerativos en columna dorsal. Aumento difuso de tamaño de glándula tiroides, con presencia de pequeños nódulos hipodensos y extensión caudal hacia mediastino anterior. Mide aproximadamente 70 mm en su diámetro sagital.

IMPRESIÓN:
Hallazgos descritos son sugerentes de enfermedad inflamatoria en la vía aérea. Bocio difuso multinodular con extensión intratorácica. Ateromatosis aórtica y de vasos supraaórticos.